Informe de TC de tórax
Hallazgos: Examen técnicamente adecuado, con buena opacificación de la arteria pulmonar y sus ramas. Defecto de llene compatible con trombo en la rama segmentaria basal anterior del lóbulo inferior derecho, de aspecto reciente. No hay signos de sobrecarga ventricular ni de infarto pulmonar en este segmento. Vía aérea principal permeable. Focos de vidrio esmerilado y relleno alveolar periféricos bilaterales, algunos de morfología redondeada, que comprometen todos los lóbulos pulmonares, con predominio posterior. No se observa derrame pleural ni neumotórax. Grandes vasos mediastínicos de calibre normal. El tronco de la arteria pulmonar mide 23 mm. Ateromatosis aórtica. Corazón de tamaño normal. No se observa derrame pericárdico. Ateromatosis coronaria. No se identifican linfonodos mayores de 10 mm. No se aprecian lesiones óseas de carácter agresivo. Esteatosis hepática. Nefrolitiasis derecha de 5 mm, no obstructiva. Divertículos colónicos no complicados.
Impresión diagnóstica: Tromboembolismo pulmonar agudo segmentario basal anterior del lóbulo inferior derecho, sin signos de sobrecarga ventricular ni infarto pulmonar en este segmento. Neumonía multifocal, con patrón altamente sugerente de COVID-19. Ateromatosis aortocoronaria. Esteatosis hepática. Nefrolitiasis derecha de 5 mm, no obstructiva. Divertículos colónicos no complicados.